Informe de TC de tórax

Hallazgos:
No se observa masa mediastínica. Linfonodos mediastínicos paratraqueales de hasta de 10 milímetros en el eje menor y algunos linfonodos hiliares de hasta 5 mm. Tráquea bronquios principales permeables. Escasas imágenes de enfisema paraseptal. Nódulo de 8 mm de diámetro en el vértice del segmento apicoposterior de lóbulo superior izquierdo (imagen 19), con imagen de broncograma o pseudoquistes en su espesor. Pequeño quiste de 6 mm de diámetro en segmento superior del lóbulo inferior izquierdo (imagen 56), con contenido aéreo. Grandes vasos mediastínicos de trayecto y calibre normales, con pequeña placa calcificada en el origen de la arteria subclavia izquierda. Corazón de tamaño normal. Pericardio fino.

Impresión:
Sin evidencias de timoma. Nódulo pulmonar sospechoso en el lóbulo superior izquierdo. Se sugiere control. Pequeño quiste en el segmento superior del lóbulo izquierdo. Enfisema leve.